HALLAZGOS: Tráquea y bronquios principales permeables, de calibre normal, con escasas secreciones mucosas. Pulmones de arquitectura conservada, sin condensaciones. Nódulo del segmento lingular inferior de 13 mm, parcialmente calcificado, sin cambios respecto a estudio previo (imagen 201). Superficies pleurales sin engrosamientos ni derrame. Linfonodos mediastínicos menores de 10 mm. Hernia diafragmática posterior izquierda, con contenido adiposo. Corazón de tamaño normal. Grandes vasos mediastínicos de calibre conservado. Arteria carótida común nace de tronco arterial braquiocefálico, como variante anatómica. Esqueleto torácico sin lesiones infiltrativas.
IMPRESIÓN DIAGNÓSTICA: Nódulo pulmonar, estable.